HALLAZGOS:
Árbol tráqueo-bronquial principal permeable. Grandes vasos mediastínicos de trayecto y calibre normal. Pulmones bien insuflados, con aumento de la atenuación bilateral con patrón en vidrio esmerilado parcheado de predominio basal y periférico. No se observa engrosamiento del intersticio axial ni periférico. No se observa derrame pleural. Se observan linfonodos mediastínicos e hiliares levemente aumentados de tamaño. Corazón de tamaño normal. Vía venosa en VCS.

IMPRESIÓN:
Los hallazgos descritos son compatibles con un compromiso inflamatorio infeccioso que puede corresponder a una neumonía viral o por germen atípico.